Tomografía computada de tórax

Descripción de hallazgos:
El examen muestra ocupación del bronquio del lóbulo inferior por componente de partes blandas, que también ocupa y dilata los bronquios segmentarios basales, a excepción del segmento superior. En la región central hiliar basal los contornos son convexos a modo de una masa a este nivel y se proyectan imágenes digitiformes hacia la periferia pulmonar que tiene aspecto de broncoceles, hallazgos que se asocia a atelectasia parcial de este lóbulo, más evidente en el segmento basal anteromedial Escaso enfisema centroacinar y pequeños nódulos centrolobulillares en los lóbulos superiores. No se observan adenopatías mediastínicas, hiliares ni parietales. Corazón de tamaño normal. Leve derrame pericárdico. Vasos mediastínicos de calibre normal. Catéter subclavio derecho con extremo en vena cava superior. Sonda enteral con extremo infradiafragmático. Estructura ósea sin hallazgos relevantes que consignar. Catéter venoso en vena cava superior.

Impresión:
Aparente masa pulmonar central izquierda con componente endobronquial. Atelectasia y broncoceles segmentarios en el LII. Leve enfisema pulmonar. Leve derrame pericárdico.